TC DE TÓRAX
HALLAZGOS: Vía aérea central permeable. Pulmones bien insuflados. Masa del lóbulo inferior derecho, de 60 mm de diámetro, en estudio previo medía 37 mm (imagen 303). Cicatriz retráctil en el lóbulo superior izquierdo, y lóbulo medio. Múltiples adenopatías en el hilio pulmonar derecho, que miden hasta 16 mm de diámetro versus 14 mm en estudio previo. Adenopatía mediastínica subcarinal de 20 mm (18 mm en estudio previo). Aorta y arteria pulmonar de calibres normales. No observo derrame pleural ni pericárdico. En la estructura ósea del tórax que no observo lesiones secundarias. Leve ateroma de la aorta torácica.
IMPRESIÓN: Masa del lóbulo inferior derecho y adenopatías hiliares y mediastínicas de aspecto neoplásico (puede corresponder a lesión primaria o secundaria) con respecto estudio previo hay crecimiento de la masa pulmonar y las adenopatías descritas. No observo nuevas lesiones.